INFORME DE TC DE TÓRAX

DESCRIPCIÓN DE HALLAZGOS:
Examen con buena opacificación de la arteria pulmonar y sus ramas, pero con artefacto de evento de movimiento lo que limita la calidad del estudio. No se observan defectos de llene en el árbol arterial pulmonar compatibles con trombos. Tronco de la arteria pulmonar de 25 mm de diámetro. Cardiomegalia global de predominio en cámaras cardíacas izquierdas. Con relación VD/VI < 1. Grandes vasos mediastínicos sin alteraciones. Ateromatosis del arco aórtico, de arterias coronarias y aorta descendente. Catéter de quimioterapia central yugular derecho con extremo distal en vena cava superior. No se observan linfonodos mediastínicos aumentados de tamaño. Derrame pleural bilateral, mayor a derecha, con densidad líquida y sin signos de loculación. Pericardio sin alteraciones. Árbol traqueo-bronquial principal permeable. Con tapones mucosos para los segmentos basal posterior, lateral y anteromedial del lóbulo inferior izquierdo. No Opacidades en vidrio esmerilado con focos de condensación peribroncovasculares de mayor cuantía en ambos lóbulos superiores y focos de condensación basal posterior y lateral y anteromedial izquierdo asociado a engrosamiento del intersticio axial bilateral también mayor en ambos lóbulos superiores. Fractura por acuñamiento de T10. Espondilosis dorsal.

IMPRESIÓN DIAGNÓSTICA:
Examen sin evidencias de tromboembolismo pulmonar. Opacidades en vidrio esmerilado bilaterales con focos de condensación peribroncovasculares y focos de condensación basales izquierdos asociado a engrosamiento del intersticio axial bilateral que podría estar en el contexto de proceso inflamatorio - Infeccioso asociado a congestión pulmonar. Derrame pleural bilateral. Cardiomegalia global. Ateromatosis aortocoronaria. Fractura por acuñamiento de T10.